Descripción de hallazgos:
Examen limitado por artefacto de movimiento. Tráquea y bronquios principales permeables. Tubo endotraqueal ubicado a 22 mm de la carina. Se observa estrechamiento de los bronquios segmentarios a la língula y segmentos inferiores del lóbulo inferior izquierdo. No se observan imágenes de condensación. No se observan nódulos pulmonares de aspecto sospechoso. Fenómenos atelectásicos bibasales de predominio derecho. Leve derrame pleural bilateral de predominio a derecha. Grandes vasos mediastínicos de calibre y trayecto normal. La aorta ascendente mide 30 mm y el tronco de la arteria pulmonar mide 25 mm. Placas calcificadas ateromatosis aórticas. Dudoso defectos de llene en ramas segmentarias superior del lóbulo inferior derecho y subsegmentaria de lóbulo posterior ipsilateral, pudieran corresponder a pequeños trombos o artefacto Corazón aumentado de tamaño. Pericardio fino. No se observan adenopatías mediastínicas. Catéteres venosos yugulares bilaterales, ambos con extremo distal en vena cava superior. Sonda enteral con extremo distal a nivel del cuerpo gástrico. Nódulo de 10 mm en cuadrantes externos de mama derecha. Esqueleto óseo torácico sin lesiones destructivas.

Impresión:
Leve derrame pleural bilateral de predominio derecho. Fenómenos atelectásicos bibasales. Cardiomegalia. Dudoso tromboembolismo pulmonar segmentario y subsegmentario del lóbulo inferior derecho.